TC de tórax

Hallazgos:
Arteria pulmonar permeable, de calibre normal. No se observan defectos de llenado sugerentes de tromboembolismo pulmonar. Aorta permeable de calibre normal. Corazón de tamaño normal. Adenopatías mediastínicas, en region prevascular, ventana aortopulmonar, paratraqueales y subcarinales, de hasta 34 mm, y en ambos hilios pulmonares. En cortes abdominales se observan adenopatías retroperitoneales. Árbol tráqueo-bronquial principal permeable. Pulmones bien insuflados, sin imágenes de condensación ni masa pulmonares. No se observa derrame pleural.

Impresión:
Examen sin signos de tromboembolismo pulmonar. Adenopatías mediastínicas e hiliares. Considerar síndrome linfoproliferativo.